Informe de TC de tórax

Descripción de hallazgos:
Árbol traqueo bronquial principal permeable. Grandes vasos mediastínicos de calibre y trayecto conservado. Escasas placas de ateromatosis cálcicas en el arco aórtico. Pulmones adecuadamente insuflados, sin imágenes de condensación evidentes. Opacidades centrolobulillares en lóbulo medio, segmento lingular del lóbulo inferior izquierdo y ambos lóbulos inferiores de predominio lóbulo inferior izquierdo. Adenopatías axilares mediastínicas e hiliares bilaterales, la mayor de ellas de 17 mm a nivel de la ventana aorto pulmonar. No se observa derrame pleural ni neumotórax. Corazón de tamaño normal. No se observa derrame pericárdico. Lesión esclerótica expansiva del arco posterior de la séptima costilla sin cambios respecto de exámenes previos.

Impresión:
Densidades centrolobulillares en campos pulmonares compatible con enfermedad de la vía aérea pequeña (bronquiolitis celular) y menos probablemente compromiso del intersticio axial intralobulillar. . Múltiples adenopatías axilares mediastínicas e hiliares compatible con diagnostico de base. Lesión expansiva del séptimo arco costal izquierdo sin cambios respecto a examen previo.